Tomografía computada de tórax

Hallazgos:
Árbol traqueo-bronquial principal permeable. Se observan múltiples pequeños nódulos sólidos pulmonares la mayor parte de ellos de distribución perilinfática y al azar, con respeto de la periferia, con un gradiente apico basal, asociado a algunas imágenes de árbol en brote. Foco de condensación de los segmentos basales del lóbulo inferior derecho. Leve a moderado derrame pleural bilateral, de predominio derecho. Superficies pleurales y pericardio sin alteraciones. Corazón de tamaño normal. Grandes vasos mediastínicos de trayecto normales. La aorta ascendente mide 32 mm y el tronco de la arteria pulmonar mide 32 mm. Adenopatías hipodensas con relace periférico paratraqueal superior derecha, subcarinal e hiliares bilaterales, la mayor mide 16 mm en el hilio derecho. Linfonodo axilar derecho y paracardíaco de 14 y 6 mm respectivamente. Esqueleto torácico sin lesiones traumáticas ni infiltrativas evidentes. Lesión quística de 31 mm en el segmento hepático I. Leve cantidad de líquido perihepático y periesplénico.

Impresión diagnóstica:
Adenopatías mediastínicas necróticas que en el contexto del paciente son compatibles con TBC. Condensación basal derecha. Múltiples pequeños nódulos pulmonares bilaterales de distribución al azar y perilinfática, sugerente de una tuberculosis miliar. Leve a moderado derrame pleural bilateral, de predominio derecho. Dilatación del tronco de la arteria pulmonar. Quiste hepático. Leve cantidad de líquido perihepático y periesplénico.